Hallazgos: Se logra adecuado contraste a nivel de arteria pulmonar y ramas segmentarias. No se observan defectos de llene sugerentes de trombos. Grandes vasos mediastínicos de trayecto y calibre normal. Tronco de la arteria pulmonar de calibre normal. Cámaras cardiacas de tamaño normal, sin desviación de septo y con relación VD/VI menor a 1. Cambios postquirúrgicos de segmentectomía parcial de la lingula. Árbol tráqueo-bronquial principal permeable. No observo focos de condensación ni nódulos de aspecto sospechoso. 2 granulomas calcificados en segmento apicoposterior de lóbulo superior izquierdo. Bandas atelectásicas en lóbulo inferior izquierdo Mínimo derrame pleural izquierdo. Leve engrosamiento pleural izquierdo en su porcion anterior en el tercio medio, asociado a escasas burbujas de aire en el plano pleural y una en mediastino prevascular, en contexto postquirúrgico. No se observa linfonodos mediastínicos aumentados de tamaño. No se observan lesiones óseas de aspecto agresivo. Suturas metálicas de esternotomía continuas.
Impresión diagnóstica: Examen negativo para tromboembolismo pulmonar. Mínimo derrame pleural izquierdo. Leve engrosamiento pleural izquierdo asociado a burbujas de aire, en contexto postquirúrgico. Bandas atelectásicas en el lóbulo inferior izquierdo. Elevación del hemidiafragma izquierdo, sugerente de parálisis diafragmática.